TC DE TÓRAX
HALLAZGOS: Aorta torácica de calibre normal. Ateromatosis parcialmente calcificada en el arco aórtico y arteria subclavia izquierda, sin estenosis significativa. No identifico hematoma murales, disección ni placas ulceradas. Arteria pulmonar de calibre normal, mide 23 mm. No identifico defecto de llene en el arbol arterial pulmonar que sean compatibles con trombos. Corazón de tamaño normal. No se identifica derrame pericárdico. No se identifican adenopatías mediastínicas. Vía aérea central permeable. No se identifican focos de condensación ni nódulos sospechosos. No observo derrame pleural ni neumotórax. Esqueleto torácico sin lesiones óseas destructivas. Cambios degenerativos de la columna dorsal.
IMPRESIÓN DIAGNÓSTICA: Sin evidencia de síndrome aórtico agudo. Ateromatosis parcialmente calcificada en arco aórtico y arteria subclavia izquierda, sin estenosis significativa.